Hallazgos: Tráquea y grandes bronquios permeables, pulmones parcialmente insuflados, finas atelectasias subsegmentarias en lóbulos inferiores. Persiste sin cambios nódulo del lóbulo inferior izquierdo de 6,4 mm (imagen 245). Nódulo del lóbulo superior derecho, que ha aumentado levemente de tamaño, mide 5 mm versus 3 mm en estudio previo (imagen 84). Nódulo cisural sin cambios (imagen 257). Corazón de tamaño normal. Aorta torácica con calcificación parcial del arco. Calcificación coronaria severa. No se demostró derrame pleural ni pericárdico. Adenopatías para esofágica baja, que ha aumentado de tamaño, en el presente control mide 17 mm, mientras que en estudio precedente medía aproximadamente 11 mm.
Impresión diagnóstica: Control de neoplasia, aumento de tamaño de adenopatías paraesofágicas baja, y de uno de los nódulos pulmonares.